Hallazgos: Tráquea y bronquios principales permeables, con engrosamiento parietal difuso y algunas impactaciones mucosas en la vía aérea distal. Masa de 69 mm que compromete los segmentos superior y basal posterior del lóbulo inferior derecho, de contornos bien delimitados, contenido heterogéneo baja densidad, que desplaza las estructuras vasculares y que determina engrosamiento de la pared de los bronquios segmentarios correspondientes segmentario, también contacta la pleura visceral del segmento basal posterior del lóbulo inferior derecho. Discreto engrosamiento liso de los septos interlobulillares del lóbulo inferior derecho. Nódulo sólido basal posterior en el lóbulo inferior izquierdo de 6 mm (imagen 392). Extenso enfisema pulmonar, de predominio paraseptal, con bulas apicales de hasta 8,5 cm. No se observa derrame pleural ni pericárdico. Linfoadenopatías hiliares derechas, subcarinales, paratraqueales inferiores bilaterales y paratraqueal superior derecha de hasta 26 mm. Pequeño linfonodo hiliar izquierdo de 9 mm. Corazón de tamaño normal. Calcificaciones coronarias. Grandes vasos de trayecto y tamaño normal. Ateromatosis de vasos supraaórticos. Placas de ateroma parcialmente calcificadas en aorta descendente. Esqueleto torácico sin lesiones infiltrativas. Secuela de fractura del sexto arco costal anterior izquierdo. Pequeña hernia hiatal por deslizamiento.
Impresión: Masa pulmonar en el lóbulo inferior derecho de aspecto neoplásico, según lo descrito. Adenopatías hiliares derechas y mediastínicas bilaterales. Engrosamiento de los septos interlobulillares del lóbulo inferior derecho, que puede estar en contexto de edema o linfangitis. Nódulo pulmonar del lóbulo inferior izquierdo, de naturaleza indeterminada. Extenso enfisema pulmonar buloso. Ateromatosis aortocoronaria. Pequeña hernia hiatal.